Tomografía computada de tórax

Descripción de hallazgos:
Vía aérea principal permeable, divertículo traqueal posterolateral derecho, sin signos de complicación. No se observa focos de condensación ni áreas de vidrio esmerilado. Engrosamientos pleuroparenquimatosos apicales posteriores bilaterales, asociados a algunas bandas con leve retracción del parénquima adyacente, inespecíficos. Nódulos sólido con broncograma aéreo de 8 mm en el segmento apicoposterior del lóbulo superior izquierdo (89), otras opacidades nodulares pequeñas peribronquiolares biapicales. No se observa derrame pleural. Leve aumento difuso de tamaño de la glándula tiroides. Grandes vasos mediastínicos de calibre normal. Corazón de tamaño normal, no se observa derrame pericárdico. Calcificaciones en arterias coronarias. No se observan adenopatías, linfonodos calcificados mediastínicos e hiliares izquierdos. Disminución difusa de la densidad hepática. Sin lesiones óseas de aspecto agresivo.

Impresión diagnóstica:
Nódulo pulmonar del LSI, de naturaleza indeterminada. Ateromatosis coronaria. Bocio leve. Esteatosis hepática difusa.